Tomografía computada de tórax

Antecedentes. Cáncer de colon en 2004. Se compara con tomografía de 2016. Hemos. Vía aérea principal permeable. No se observa condensaciones. Algunos nódulos pulmonares bilaterales, el mayor cisural izquierdo de 7 mm, sin cambios en número ni tamaño. No se observa derrame pleural. Grandes vasos mediastínicos de calibre normal, permeables. Dilatación de arterias bronquiales desde aorta descendente, hasta 3 mm. Corazón de tamaño normal. Leve cantidad de líquido pericárdico. No se observa adenopatías. Esqueleto torácico sin lesiones destructivas.

Impresión diagnóstica:
Pequeños nódulos pulmonares bilaterales de naturaleza indeterminada, sin variaciones. Dilatación de arterias bronquiales. Leve derrame pericárdico.